Informe de TC de tórax
Descripción de hallazgos: Corazón de tamaño normal. La aorta ascendente mide 20 mm, la descendente 13 mm y la arteria pulmonar principal 21 mm. Las paredes de la aorta se observan bien definidas. No se observan imágenes de hematoma ni disección. Linfonodos mediastínicos de tamaño normal. Pericardio normal. Tráquea y bronquios principales permeables. Parénquima pulmonar de estructura normal. Opacidad nodular de 4 mm en el segmento anterior del lóbulo inferior derecho. Superficies pleurales normales.
Impresión: Sin evidencias de hematoma intramural o disección aórtica. Opacidad nodular en el lóbulo inferior derecho, más probablemente una opacidad residual.